Hallazgos:
Se logra adecuado contraste a nivel de arteria pulmonar y ramas segmentarias. No se observan defectos de llene sugerentes de trombos. Aorta y vasos supraaórticos de trayecto y calibre normal. Placas ateromatosas calcificadas en aorta descendente proximal y arterias subclavias. Árbol tráqueo-bronquial principal permeable. Pulmones bien insuflados, sin imágenes de condensación. Nódulos sólidos de 3 mm en segmentos anterior del LSD y lateral del LMD. No se observa derrame pleural. No se observan linfonodos mediastínicos aumentados de tamaño. Corazón de tamaño normal

Impresión diagnóstica:
Nódulos pulmonares de naturaleza indeterminada.